Hallazgos:
Cateter de quimioterapia en región pectoral derecha Árbol tráqueo-bronquial principal permeable. Grandes vasos mediastínicos de trayecto y calibre normal. Calcificaciones parietales aorticas. Cateter en vena cava superior. Pulmones bien insuflados, sin sombras de condensación. Nódulo de 4 mm en el segmento basal posterior del LII. Nódulo de 3 mm en el lóbulo medio. En ambos pulmones se observa además pequeños nódulos pulmonares no mayores de 2 mm de diámetro, que impresionan corresponder a impactación de la vía aérea pequeña. Disminución de volumen del segmento superior del LII, con algunas bronquiectasias cilindricas y una bronquiectasia quistica en relacion a él. No se observa derrame pleural. No se observa linfonodos mediastínicos aumentados de tamaño. Corazón de tamaño normal. Calcificaciones parietales aorticas.

Impresión diagnóstica:
Nódulos pulmonares de aspecto inespecifico. Ateromatosis calcica aortica y coronaria.